TOMOGRAFÍA COMPUTADA DE TÓRAX
DESCRIPCIÓN DE HALLAZGOS: Examen parcialmente limitado por artefacto de movimiento respiratorio. Árbol traqueo-bronquial principal permeable. Bronquiectasias cilíndricas hacia ambos ápices pulmonares, asociado a opacidades pleuropulmonares, con algunas calcificaciones, que impresiona de aspecto cicatricial, también se identifica en menor medida hacia el segmento superior del lóbulo inferior izquierdo. Calcificación periférica en el LII. Opacidades reticulares subpleurales de aspecto inespecífico. Nódulo pulmonar subpleural de 5 mm en el segmento basal posterior del LII (imagen 89, serie 4). Nódulo de aspecto poligonal de ubicación periférica en el segmento basal anterior del LID, que impresiona corresponder a un linfonodo. No se observa derrame pleural ni pericardico. Corazón de tamaño normal. Grandes vasos mediastínicos de trayecto y calibre normales. En particular no se observan defectos de llenes compatibles con trombosis en este estudio no dirigido. Ateromatosis cálcica del arco aórtico, con extensión hacia los vasos supraaorticos y de las arterias coronarias. Linfonodos mediastinicos parcialmente calcificados. No se observan linfonodos mediastínicos aumentados de tamaño. Esqueleto torácico sin evidencia de lesiones óseas traumaticas ni destructivas.
IMPRESIÓN DIAGNÓSTICA: Sin evidencias de enfermedad neoplásica. Opacidades pleuropulmonares superiores de aspecto cicatricial. Opacidades reticulares subpleurales inespecíficas. Ateromatosis cálcica aórtica, de los vasos supraórticos y de las arterias coronarias.